Informe de TC de tórax
Descripción de hallazgos: Árbol traqueo-bronquial principal permeable. Pulmones sin imágenes de condensación ni nódulos. Superficies pleurales y pericardio sin alteraciones. Corazón de tamaño normal. Grandes vasos mediastínicos de trayecto y calibre normales. No se observan linfonodos mediastínicos aumentados de tamaño. En particular no se observan lesiones esofágicas ni neumomediastino. Esqueleto torácico sin lesiones.
Impresión diagnóstica: Examen sin hallazgos patológicos.